Informe de TC de tórax

Hallazgos:
Se cuenta con examen previo del 13 de Julio del 2011 para comparar. Árbol traqueobronquial principal permeable. Corazón de tamaño conservado. No se identifica derrame pericárdico. Aorta y ramas supraaórticas principales de calibre conservado. No se identifican linfonodos mediastínicos mayores de 10 mm. No se identifican focos de condensación. No se observa derrame pleural ni neumotórax. Nódulo de 3 mm de diámetro en el segmento superior del lóbulo inferior izquierdo, sin cambios respecto a examen previo. No se identifican aparición de otros nódulos. No se observa derrame pleural ni neumotórax. En los cortes altos del abdomen se observa una imagen densa en el interior de la vesícula biliar compatible con litiasis, de 12 mm de diámetro. Litiasis renal derecha de 4 mm. El examen en ventana ósea no evidencia alteraciones relevantes que consignar.

Impresión diagnóstica:
Control de ESP, sin variaciones al comparar con estudio previo. Nódulo pulmonar izquierdo, sin cambios respecto a examen previo disponible. Colelitiasis. Litiasis renal derecha.